Descripción de hallazgos:
Aorta torácica de calibre y trayecto conservados en todos sus segmentos. No se observa engrosamiento parietales, hematoma intramural ni flap de disección. Orígenes de los troncos supraaórticos, tronco celíaco, arteria mesentérica superior, arterias renales y arteria mesentérica enfermedad permeables y de calibre conservado. Arterias polares renales bilaterales. Tronco de la arteria pulmonar de 24 mm de diámetro. Corazón de tamaño normal. Linfonodos mediastínicos de tamaño normal. Superficies pleurales y pericardio sin alteraciones. Árbol traqueo-bronquial principal permeable. Pulmones sin imágenes de condensación ni nódulos sospechosos. Esqueleto torácico sin lesiones infiltrativas.

Impresión diagnóstica:
Examen sin hallazgos patológicos.